TC DE TÓRAX
HALLAZGOS: El árbol traqueobronquial principal se observa permeable. No se observa focos de condensación. Los nódulos pulmonares descritos en el LSD presentan similares características y no han aumentado de tamaño (Imagen 75, 99 y 100). El nódulo del segmento basal posterior del LID, se asocia a leve dilatación bronquiolar, está de similar tamaño (Imagen 248). Nódulo sólido de 3 mm en el segmento apicoposterior del LSI (Imagen 67). No se aprecia nuevos nódulos. No se observa linfonodos mediastínicos aumentados de tamaño. No se aprecia derrame pleural. Corazón de tamaño normal. Pericardio sin alteraciones. Grandes vasos mediastínicos de calibre y trayecto conservado. Nódulo suprarrenal izquierdo conocido.
IMPRESIÓN DIAGNÓSTICA: Nódulos pulmonares en control, estables desde 2011.